Tomografía computada de tórax

Hallazgos:
Examen técnicamente adecuado con buena opacificación de la arteria pulmonar y sus ramas. No se observan defectos de llene en el árbol arterial pulmonar compatibles con trombos. Tronco de la arteria pulmonar de 31mm de diámetro. Cámaras cardiacas de tamaño conservado con relación VD/VI <1. Ateromatosis aórtica. Resto de grandes vasos mediastinicos sin alteraciones. Superficies pleurales y pericardio sin alteraciones. Árbol traqueo-bronquial principal permeable. Banda cicatricial y bronquiectasias en el LSD. A nivel pulmonar se aprecian extensas zonas de atenuación diferencial en patrón mosaico de perfusión asociado a hallazgos sugerentes de enfermedad previa de la vía aérea en zonas de menor atenuación. Se observan imágenes de condensación rectangular en LSD, redondas en LII y en bandas en LID asociado a focos de vidrio esmerilado en su periferia. Granulomas calcificados en ambos lóbulos superiores. Espondilosis dorsal, resto del esqueleto torácico sin alteraciones.

Impresión diagnóstica:
Examen sin evidencia de tromboembolismo pulmonar. Focos de consolidación y opacidades en vidrio esmerilado como hallazgos atípicos de infección por COVID-19. Signos de obstrucción de la vía aérea distal. Ateromatosis aórtica.